Tomografía computada de tórax
Hallazgos: Vía aérea principal permeable. Engrosamiento y calcificación difusa de la pared traqueal. Condensación y atelectasia del lóbulo inferior izquierdo, con algunos broncolitos en su espesor. Nódulos pulmonares bilaterales sólidos de distribución al azar, de distintos tamaños, algunas confluentes, que varían entre uno y 27 mm. Derrame pleural izquierdo moderado, con engrosamiento nodular difuso de la pleura . También se observa algunos nódulos en la superficie pleural basal derecha. Pequeña imagen quística pulmonar de 8 mm en el segmento superior del lóbulo inferior derecho, inespecífica. Grandes vasos mediastínicos de calibre conservado. Calcificaciones parietales aórticas. Corazón de tamaño normal. Linfonodos mediastínicos paraaórticos, mamarios e hiliares izquierdos de hasta 17 mm. Esqueleto torácico sin lesiones destructivas. Vesícula biliar escleroatrófica, con calcificaciones. Imagen focal hipodensa de 50 mm en el domo hepático. Masa con densidad partes blandas y calcificaciones gruesas en relación con la cola del páncreas y el hilio esplénico, de aproximadamente 9 cm.
Impresión: Engrosamiento pleural izquierdo asociado a moderado derrame y nódulos pulmonares bilaterales compatibles con implantes secundarios. Condensación y atelectasia basal izquierda. Adenopatías mediastínicas e hiliares izquierdas. Por los hallazgos descritos en el abdomen, se sugiere complementar estudio con tomografía computada de abdomen y pelvis con contraste.